Hallazgos:
Vía aérea principal permeable. El nódulo del segmento superior del lóbulo inferior derecho a disminuido de tamaño (imagen 76). El nódulo subpleural de 7 mm del lóbulo inferior derecho (imagen 109) no ha variado. No se observan nuevos nódulos pulmonares. Persisten algunas densidades de aspecto residual en el lóbulo medio, língula y lóbulo inferior izquierdo, asociadas a bronquiectasias por tracción. No se observa linfonodos mediastínicos aumentados de tamaño. Cámaras cardíaca de tamaño normal. Pericardio fino. Catéter de quimioterapia con su extremo distal en vena cava superior.

Impresión:
Pequeños nódulos pulmonares, uno de ellos estable y otro en remisión parcial.